Tomografía computada de tórax

Descripción de hallazgos:
Tráquea y bronquios principales permeables. No se observa focos de condensación. Banda parenquimatosa de aspecto residual en el lóbulo superior izquierdo. No se identifica nódulos pulmonares mayores de 4 mm. Superficies pleurales sin alteraciones. Corazón de tamaño normal. Calcificaciones en válvula aórtica y en el anillo mitral. Grandes vasos del mediastino de calibre normal. Placas de ateroma calcificadas en aorta, subclavia izquierda, tronco braquioefálico derecho y arterias coronarias. No se observa linfonodos mediastínicos mayores de 10 mm. Várices periesofágicas inferiores. No se observa lesión ósea traumática ni destructiva del esqueleto torácico.

Impresión:
Estudio sin evidencia de diseminación torácica. Ateromatosis aórtica, de vasos supraaórticos y coronarios.